INFORME DE TC DE TÓRAX

HALLAZGOS:
Árbol traqueo bronquial principal permeable. Leve engrosamiento parietal de la vía aérea. Pulmones adecuadamente insuflados. No se observa focos de condensación. Opacidades pleuroparenquimatosas apicales residuales. Nódulo pulmonar sólido (imagen 122) de 3 mm en el segmento superior del lóbulo inferior izquierdo, de 2 mm en el segmento anterior del lóbulo superior izquierdo (101) y otro nódulo sólido de 3 mm (imagen 200) en la língula. No se observa derrame pleural. Mínimo enfisema paraseptal. Tenues micronódulos subsólidos centrolobulillares bilaterales de predominio superior y periférico. Opacidades reticulares subpleurales en la porción media de los lóbulos inferiores, siendo mayor a derecha, con algunas escasas bronquiolectasias por tracción. No se observa panal. Superficie pleural y pericárdica sin alteraciones. Corazón de tamaño aumentado a expensas de las cavidades derechas. Vasos mediastínicos de trayecto y calibre normales, el tronco de la arteria pulmonar mide 25 mm. Placas de ateroma de predominio hipodenso aórticas. No se observa linfonodos mediastínicos aumentados de tamaño, algunos están calcificados. Linfonodos hiliares de hasta 8 mm. Espondilosis dorsal.

IMPRESIÓN:
Mínimo enfisema pulmonar y signos de enfermedad pulmonar relacionada a tabaco. Nódulos pulmonares bilaterales, indeterminados. Ateromatosis aórtica.